TC de tórax

Descripción de hallazgos:
Árbol traqueo bronquial principal permeable. No se observa focos de condensación. No se identifica nódulos mayores a 5 mm. No se observa derrame pleural. Corazón de tamaño normal. Pericardio sin alteraciones. Grandes vasos mediastínicos de trayecto y calibre conservado. No se observa adenopatías mediastínicas. No se observa lesiones destructivas evidentes en el esqueleto torácico. Reservorio de quimioterapia en región pectoral izquierda, con catéter con extremo distal en vena cava superior.

Impresión:
Sin evidencias de diseminación secundaria.